INFORME DE TC DE TÓRAX

HALLAZGOS:
Tráquea y bronquios centrales permeables. No se observan nódulos pulmonares. En el parénquima se aprecia un compromiso intersticial difuso, caracterizado principalmente por áreas de panalizacion de predominio cortical, mayor en las regiones inferiores. En las regiones superiores de ambos pulmones algunas imágenes quísticas son de mayor tamaño e impresionan corresponder a bulas enfisematosas, la mayor de ellas ubicada a derecha, de 2.6 cm. Junto a las áreas de panalización descritas se observan bronquios dilatados y de pared irregular, correspondiente a bronquiectasias por tracción. No se observan áreas de atrapamiento aéreo ni focos de relleno alveolar. En el mediastino los grandes vasos tienen configuración y calibre conservado. El tronco de la arteria pulmonar mide 3 cm de diámetro. Corazón de tamaño normal. Linfonodos hiliares y mediastínicos de tamaño normal.

IMPRESIÓN:
Hallazgos compatibles con fibrosis pulmonar. Sus características son compatibles con UIP. Enfisema pulmonar.